Tomografía computada de tórax
Hallazgos: Obs estenosis vascular hepática, trasplante hepático reciente, cursando con hepatitis. Se compara con tomografía del 16 de mayo de 1019. Hallazgos. Vía aérea principal permeable. Se ha retirado el tubo traqueal. Se han resuelto los focos de condensación descritos en examen previo, persistiendo sólo tenue vidrio esmerilado perihiliar bilateral. Derrame pleural derecho moderado, sin signos de loculación, algo mayor que en examen previo. Atelectasia parcial del lóbulo inferior derecho y atelectasias lineales basales izquierdas. No se observa neumotórax. Grandes vasos del mediastino permeables y de calibre conservado. Corazón de tamaño normal, no se observa derrame pericárdico, tampoco adenopatías. Catéter yugular derecho con extremo distal en vena cava superior. Sonda enteral avanzada a abdomen. Fractura costal derecha sin cambios. Sin lesiones óseas de carácter agresivo.
Impresión: Resolución de los focos de condensación bilaterales. Derrame pleural derecho moderado.